TC DE TÓRAX

DESCRIPCIÓN DE HALLAZGOS:
Artefacto por movimiento respiratorio. Vía aérea principal permeable. No se observa condensaciones ni nódulos pulmonares de carácter sospechoso. Pequeño nódulo sólido de 4 mm en el segmento apicoposterior de lóbulo superior izquierdo (143). Bandas atelectásicas en língula y lóbulos inferiores. Leve enfisema pulmonar paraseptal. No se observa derrame pleural ni neumotórax. La aorta ascendente mide 39 mm. Calcificaciones parietales en todos los segmentos de la aorta y en troncos supraaórticos. Tronco arterial pulmonar de calibre normal. Corazón de tamaño aumentado por dilatación de las aurículas, mayor a derecha; extensas calcificaciones en arterias coronarias. No se observa derrame pericárdico. No se identifica adenopatías. Sin lesiones óseas de carácter agresivo. Pequeños nódulos en istmo y lóbulo tiroideo izquierdo. Menor tamaño del riñón izquierdo.

IMPRESIÓN DIAGNÓSTICA:
Sin evidencias de neumonía. Ateromatosis aortocoronaria. Enfisema pulmonar. Dilatación biauricular.